TOMOGRAFÍA COMPUTADA DE TÓRAX

HALLAZGOS:
Tubo traqueal con extremo a 2 cm de la carina. Pulmones hipoinsuflados. Árbol traqueo-bronquial principal permeable. No se observa condensación ni nódulos pulmonares. Atelectasia parcial de ambos lóbulos inferiores. No se aprecia derrame pleural. Corazón aumentado de tamaño, con dilatación biauricular. Pericardio sin alteraciones. Grandes vasos mediastínicos de trayecto y calibre normales. Placas de ateroma calcificados en aorta, ramas supraaórticas y arterias coronarias. El tronco de la arteria pulmonar mide 29 mm. Linfonodos paraaórtico de hasta 9 mm. Bocio multinodular, con un nódulo a derecha de 23 mm. Esqueleto torácico sin lesiones destructivas.

IMPRESIÓN DIAGNÓSTICA:
Atelectasia parcial de ambos lóbulos inferiores. Cardiomegalia. Adenopatía paraaótica, inespecífica. Ateroesclerosis aortocoronaria. Pequeños nódulos pulmonares basales bilaterales